TC de tórax

Hallazgos:
Traquea y bronquios permeables. No hay neumotorax, neumomediastino ni derrame pleural. Corazon normal . no hay derrame pericardico. Algunos focos de vidrio esmerilado en bases pulmonares con aspecto de contusiones pulmonares. Hígado de forma tamaño y densidad conservada, no se observan lesiones focales. Venas porta y suprahepáticas permeables. Vesícula biliar contenido homogéneo hipodenso. Vía biliar de calibre normal. Riñones de forma y tamaño normal sin hidronefrosis. Páncreas, bazo y suprarrenales de forma, tamaño y densidad normales. Aorta y cava permeables y de calibre normal. Marco cólico , asas de intestino delgado sin alteraciones. Estomago parcialmente distendido sin alteración evidente. Útero y anexos normales. Vejiga contenido hipodenso homogéneo. Foco de contusion en partes blandas del celular subcutaneo gluteo izquierdo.

Impresión diagnóstica:
Focos de contusion pulmonar en ambas bases pulmonares. Foco de contusion gluteo izquierdo en celular sub cutaneo sin hematoma ni hemorragia.